TC de tórax
Hallazgos: Examen técnicamente adecuado, con buena opacificación de la arteria pulmonar y sus ramas. No se observan defectos de llene en el árbol arterial pulmonar compatibles con trombos. Tronco de la arteria pulmonar de 30 mm de diámetro. Cámaras cardiacas aumentada de tamaño, con relación VD/VI > 1. Grandes vasos mediastínicos sin alteraciones. No se observan linfonodos mediastínicos aumentados de tamaño. No se observa derrame pleural ni derrame pericárdico. Árbol traqueo-bronquial principal permeable. Múltiples focos de relleno alveolar bilaterales, algunas de aspecto pseudo nodular con algunas áreas en vidrio esmerilado, mayores hacia los segmentos basales, asociado a discreto engrosamiento de las paredes bronquiales. Imagen nodular cisural derecho, de aspecto poligonal, mide 10 mm que impresiona corresponder a un linfonodo. Esqueleto torácico sin lesiones. Rectificación de la columna dorsolumbar
Impresión: Examen sin evidencias de tromboembolismo pulmonar. Múltiples focos de relleno alveolar bilaterales, que podría estar en contexto de cuadro inflamatorio-infeccioso. Se sugiere controlar evolución. Leve cardiomegalia, a expensas de las cavidades cardíacas derechas. Leve dilatación del tronco de la arteria pulmonar.